Informe de TC de tórax
Hallazgos: Extenso neumomediastino, con extensión a la pared torácica, espacio extrapleural e intersticio peribroncovascular en ambos lóbulos inferiores y lóbulo medio. No se observa foco de condensación pulmonar. No se observa neumotórax ni derrame pleural. Tráquea y bronquios principales permeables. Estructuras vasculares mediastínicas de trayecto y calibre normales. Corazón de tamaño normal. Pericardio fino. Esófago de calibre normal. No se observa linfonodos mediastínicos aumentados de tamaño.
Impresión diagnóstica: Neumomediastino.